Informe de TC de tórax

Descripción de hallazgos:
Tráquea y bronquios principales permeables. Secreciones en el lumen de la tráquea. Ocupación completa por contenido hipodenso del lumen del bronquio lobar inferior derecho. Focos de condensación mal delimitados en los lóbulos inferiores. No se observa nódulos de aspecto sospechoso. Leve derrame pleural bilateral. Grandes vasos mediastínicos permeables y de calibre conservado, con algunas placas de ateroma parietales aórticas y en troncos supraaórticos. Dilatación y defecto de llene hipodenso en rama de la arteria pulmonar del segmento basal posterior del lóbulo inferior derecho compatible con trombos. Corazón de tamaño normal, leve derrame pericárdico. Calcificaciones en arterias coronarias No se observa adenopatías. No se observa lesiones óseas infiltrativas. Irregularidad de arcos costales, inespecífica, pudiera ser secuelar.

Impresión:
Focos de condensación en lóbulos inferiores, con signos de obstrucción bronquial por secreciones en el lóbulo inferior derecho. Leve derrame pleural bilateral y leve derrame pericárdico. Tromboembolismo pulmonar segmentario basal derecho, sin signos de sobrecarga ventricular derecha. Ateromatosis aortocoronaria.